TC DE TÓRAX
HALLAZGOS: Árbol traqueo- bronquial principal permeable. Grandes vasos mediastínicos de calibre y trayecto normal. Ateromatosis calcificada aórtica y en el origen de la arteria subclavia derecha. No se observa focos de condensación. Pequeño nódulo subsólido de 3 mm en el segmento apical del lóbulo superior derecho, inespecífico. No se observa nódulos sospechosos. Algunas finas bandas atelectásicas en las bases pulmonares. No se observa adenopatías mediastínicas No se identifica derrame pleural ni pericárdico. Corazón de tamaño normal. Pequeño foco nodular esclerótico en el octavo arco costal posterior izquierdo, inespecífico, puede corresponder a foco de enostosis.
IMPRESIÓN: Ateromatosis aórtica.